DESCRIPCIÓN DE HALLAZGOS: Examen técnicamente adecuado, con buen contraste de la arteria pulmonar y sus ramas. No se observan defectos de llene en el árbol arterial pulmonar compatibles con TEP. Tronco de la arteria pulmonar de 24 mm de diámetro. Relación VD/VI < 1. Grandes vasos mediastínicos de trayecto y calibre normal. Árbol tráqueo-bronquial principal permeable. Pulmones bien insuflados, sin sombras de condensación ni nódulos. No se observa derrame pleural. No se observa linfonodos mediastínicos aumentados de tamaño. Corazón de tamaño normal. Nódulos tiroideos bilaterales. Dos pequeños granulomas calcificados en el segmento VII del hígado. Espondilosis dorsal.
IMPRESIÓN DIAGNÓSTICA: Examen negativo para TEP.